Informe de TC de tórax
Hallazgos: Examen técnicamente correcto con una adecuada opacificación de la arteria pulmonar y sus ramas principales. En relación a los segmentos lateral y posterior de las ramas para el lóbulo inferior derecho y la rama para el lóbulo medio se identifican defectos de llene centrales, que distienden el vaso, compatibles con trombos. Tronco de la arteria pulmonar de 24 mm de diámetro. Cámaras cardiacas de tamaño conservado, con relación VD/VI < 1. Grandes vasos mediastínicos sin alteraciones. Arbol tráqueo bronquial principal permeable. Presencia de enfisema paraseptal. Se identifica un pequeño foco de condensación en segmento lingular inferior. No se identifican linfonodos mayores a 10 mm. No se identifican lesiones óseas traumáticas ni destructivas en estas proyecciones. Leve acuñamiento de cuerpos vertebrales dorsales medios.
Impresión diagnóstica: Signos de tromboembolismo pulmonar agudo, no asociándose a sobrecarga de cavidades derechas. Derrame pericárdico leve. Foco de condensación lingular izquierdo, inespecífico.